Informe de TC de tórax

Hallazgos:
Examen técnicamente adecuado, con buena opacificación de la arteria pulmonar y sus ramas. Pequeño defecto de llene en rama subsegmentaria para el segmento basal lateral del lóbulo inferior izquierdo, sugerente de trombo agudo. El tronco de la arteria pulmonar mide 28 mm de diámetro. Corazón aumentado de tamaño, principalmente a expensas de ambas aurículas, con relación VD/VI <1. No se observa derrame pericárdico. Calcificaciones coronarias. Restantes grandes vasos mediastínicos de trayecto calibre habitual. Ateromatosis cálcica del arco aórtico y aorta descendente. No se observan linfonodos mediastínicos aumentados de tamaño. Árbol traqueobronquial principal permeable. Opacidades en vidrio esmerilado difusas bilaterales, con compromiso de todos los lóbulos pulmonares, asociado a engrosamiento del intersticio axial y engrosamiento septal liso. Atelectasia parcial basal posterior del lóbulo inferior derecho y algunas bandas atelectásicas bibasales. Leve derrame pleural derecho, con densidad líquida, sin signos de loculación, algo menor que en estudio previo. Estructura ósea sin lesiones de aspecto agresivo. Acuñamiento anterior del cuerpo vertebral de L1, no presente previamente.

Impresión:
Signos sugerentes de tromboembolismo pulmonar agudo subsegmentario basal izquierdo, sin signos de sobrecarga derecha. Cardiomegalia global. Signos de edema pulmonar. Atelectasias subsegmentarias bibasales. Derrame pleural derecho leve, de menor cuantía. Ateromatosis aortocoronaria. Fractura con acuñamiento anterior del cuerpo vertebral de L1, de reciente aparición.